TOMOGRAFÍA COMPUTADA DE TÓRAX
HALLAZGOS: Examen técnicamente adecuado, con buena opacificación de la arteria pulmonar y sus ramas. No se observan defectos de llene en el árbol arterial pulmonar compatibles con trombos. Tronco de la arteria pulmonar de calibre normal. Cámaras cardiacas de tamaño conservado, con relación VD/VI < 1. Aorta permeable y de calibre normal. No se observan linfonodos mediastínicos aumentados de tamaño. Derrame pleural laminar bilateral. Árbol traqueo-bronquial principal permeable. Significativo aumento de la densidad y extensión de las opacidades pulmonares parcheadas, siendo actualmente la mayoría focos de condensación, de predominio periférico y posterior. Esqueleto torácico sin lesiones traumáticas ni infiltrativas evidentes. Pequeña hernia hiatal por deslizamiento. Leve aumento difuso de tamaño de la glándula tiroides. Engrosamiento mucoso de los senos maxilares, mayor a izquierda.
IMPRESIÓN: Examen sin evidencias de tromboembolismo pulmonar. Aumento del compromiso pulmonar multifocal. Bocio difuso. Pequeña hernia hiatal.